Hallazgos: Vía aérea central principal permeable. Pulmones sin imágenes de condensación. Han aparecido numerosos nódulos pulmonares sólidos de distribución predominantemente periféricos, el mayor de ellos mide 7 mm en el segmento basal lateral del LID (imagen 243) y de 6 mm en la bifurcarción de los bronquios para los segmentos basal posterior y lateral del LII (imagen 201). Nódulos mixtos de 5 y 7 mm ubicados en el segmento superior del LII (imagen 164) Superficies pleurales y pericardio sin alteraciones. Corazón de tamaño normal. Ateromatosis calcificada aortica y coronaria. Grandes vasos mediastínicos de calibre y trayecto normales. Arteria vertebral izquierda hipoplásica. No se observa linfonodos mediastínicos aumentados de tamaño. Esqueleto torácico sin lesiones traumáticas ni infiltrativas evidentes.
Impresión diagnóstica: Nódulos pulmonares de reciente aparición compatibles con implantes secundarios.